Tomografía computada de tórax
Hallazgos: Árbol traqueo-bronquial principal permeable. Áreas de opacidades reticulares asociadas a vidrio esmerilado, bronquiectasias y bronquioloectasis de distribución parcheada, periférica y peribroncovascular, con leve predominio hacia las bases, sin panalización como rasgo predominante. Algunos quistes pulmonares. Leve enfisema paraseptal pulmonar bilateral. Nódulo sólido de 12 mm en el segmento superior del lóbulo inferior derecho (imagen 147). Nódulo sólido de 7 mm, ubicado en segmento superior de lóbulo inferior izquierdo (imagen 147). Superficies pleurales y pericardio sin alteraciones. Adenopatías en grupos paratraqueal superior e inferior derecho, paratraqueal inferior izquierdo, paraaórtico, subcarinales, hiliares, prevasculares y paraesofágicos, la mayor en grupo paratraqueal derecho, que mide 20 mm. Corazón de tamaño normal. Grandes vasos mediastínicos de calibre y trayecto normal. Tronco de arteria pulmonar mide 28 mm. Esqueleto torácico sin lesiones traumáticas ni destructivas.
Impresión: Enfermedad pulmonar intersticial fibrosante con patrón inconsistente con UIP. Entre los diagnósticos diferenciales considerar neumonitis por hipersensibilidad crónica. Nódulos pulmonares bilaterales de naturaleza indeterminada. Adenopatías mediastínicas. Leve enfisema pulmonar.